TOMOGRAFÍA COMPUTADA DE TÓRAX
HALLAZGOS: Traquea y bronquios permeables, de calibre normal. Parénquima pulmonar sin focos de condensación ni nódulos sospechosos. No se observa derrame pleural. Grandes vasos del mediastino de trayecto y calibre conservado. Aterosclerosis aórtica y coronaria. Corazón de tamaño normal. No se observan linfonodos hiliares o mediastínicos aumentados de tamaño. Cambios quirúrgicos de una gastrectomía. No se identifican lesiones óseas.
IMPRESIÓN: Examen sin hallazgos sugerentes de diseminación de su enfermedad en el tórax.